TC de tórax

Descripción de hallazgos:
Árbol traqueo-bronquial principal permeable. Engrosamiento bronquial difuso. Secreciones traqueales. No se identifica focos de condensación. Nódulo sólido de 10 mm en el segmento basal posterior del lóbulo inferior derecho (imagen 249), sin calcificaciones en su espesor, de bordes bien definidos y contorno lobulado. Micronódulos centrolobulillares periféricos en los lóbulos superiores, posiblemente bronquiolitis respiratoria en relación con el tabáquico. Imagen nodular de baja densidad en el segmento superior del lóbulo inferior izquierdo de 30 mm en su eje mayor, con una pequeña calcificación periférica y una bifurcación a modo de división bronquial, produce leve retracción de la pleura adyacente. Enfisema centrolobulillar moderado. No se observa derrame pleural. Dilatación auricular izquierda. Pericardio sin alteraciones. Ateromatosis coronaria mayor a izquierda. Grandes vasos mediastínicos de trayecto y calibre normal. Ateromatosis del arco, porción torácica y abdominal de la aorta. Dispositivo de marcapaso en región pectoral izquierda con electrodos distales en aurícula y ventrículo derecho. No se identifica linfonodos mediastínicos mayores 10 mm. Esqueleto torácico sin lesiones óseas de aspecto agresivo. Tiroides multinodular. Pequeña hernia hiatal por deslizamiento. Nódulo hipodenso de aspecto quístico en el lóbulo caudado del hígado de 17 mm. Fina calcificación suprarrenal derecha. Pequeñas calcificaciones mamarias y linfonodo mamario izquierdo calcificado.

Impresión:
Nódulo sólido en el lóbulo inferior derecho, de naturaleza indeterminada. Opacidad nodular del lóbulo inferior izquierdo, que por su características, puede corresponder a un broncocele. Enfisema pulmonar. Dilatación auricular izquierda. Ateromatosis aortocoronaria. Hernia hiatal. Bocio nodular.